Tomografía computada de tórax

Hallazgos:
Tubo traqueal bien situado. Al comparar con estudio previo han disminuido significativamente las imágenes de condensación pulmonar. Actualmente se observan condensaciónes en segmentos basales de los lóbulos inferiores, mayor a derecha, en las misma ubicación que se observaba en estudio previo del 27 de marzo. En el resto del parénquima pulmonar destacan opacidades en vidrio esmerilado de distribución parcheada. El corazón ha disminuido de de tamaño al comparar con estudio previo. Leve derrame pericardico. Leve derrame pleural bilateral. Vía venosa con extremo en vena cava superior. Linfonodos mediastínicos levemente prominentes, han disminuidos de tamaño al comparar con estudios previos. Aumento de calibre de la arteria pulmonar, mide 32 mm.

Impresión:
Disminución significativa de los extensos focos de condensación visibles en estudio anterior. Leve derrame pleural bilateral. Disminución de tamaño de las adenopatías mediastínicas. Disminución de tamaño del corazón. Aumento de calibre de la arteria pulmonar. Leve derrame pericárdico.